TC de tórax

Hallazgos:
Se logra adecuado contraste de arteria pulmonar y ramas segmentarias. Recanalización casi completa de trombos identificados en estudio previo, persistiendo finos más lineales en la rama para el lóbulo inferior derecho y trombos adheridos a la pared del vaso en la rama para el lóbulo inferior izquierdo.. Tronco de la arteria pulmonar es de calibre normal, mide 23mm, previamente medía 30 mm. Cámaras cardíacas de tamaño normal, sin desviación de septo y con relación VD/VI menor a 1. No se observa trombos intracavitarios. Restantes vasos mediastínicos de trayecto y calibre normal. Como variante anatómica la arteria vertebral izquierda emerge del arco aórtico. Árbol tráqueo-bronquial principal permeable. Pulmones sin imágenes de condensación. Atelectasias subsegmentarias basales derechas. No se observa nódulos pulmonares sospechosos. No se observa derrame pleural. No se observa linfonodos mediastínicos aumentados de tamaño. Esqueleto torácico sin lesiones destructivas.

Impresión diagnóstica:
Control de TEP de junio de 2016, con signos de recanalización casi completa de arterias pulmonares y trombos residuales en arterias para los lóbulos inferiores.